TC de tórax
Hallazgos: Tráquea y bronquios principales permeables, de calibre normal. Se identifican dos nódulos sólidos, uno en el segmento posterior del lóbulo superior derecho en relación a la cisura mayor, de bordes espiculados y que mide 8 mm (imagen 134) y otro en el segmento basal posterior del lóbulo inferior derecho que mide 5 mm (imagen 264), éste último sin cambios respecto a estudio previo. Además se identifican múltiples granulomas calcificados. No se observa condensación, derrame pleural ni neumotórax. Engrosamientos pleurales leves asociados a placas calcificadas. No se observan linfonodos mediastínicos mayores de 10 mm. Receso pericárdico en bifurcación de arteria pulmonar. Corazón de tamaño normal. Calcificación en válvula mitral y aórtica. Grandes vasos mediastínicos de trayecto y calibre normal. Ateromatosis con placas calcificadas en aorta, vasos coronarios y supraaórticos. Cambios degenerativos de columna vertebral. Angulación anterior del apéndice xifoides. Esqueleto torácico sin alteraciones infiltrativas.
Impresión: Nódulo pulmonar superior derecho inespecífico y que plantea el diagnóstico diferencial con una lesión inflamatoria. Se sugiere controlar en 4-6 semanas. Placas pleurales bilaterales que pueden estar en contexto de exposición a asbesto. Calcificación de válvula mitral. Ateromatosis aortocoronaria.